Tomografía computada de tórax
Hallazgos: Tráquea y bronquios principales permeables. Escasas imágenes de impactación mucosa de la vía aérea distal. No se identifican imágenes de condensación ni nódulos pulmonares mayores de 3 mm de aspecto sospechoso. Opacidades pleuroparenquimatosa biapicales, aspecto residual. Grandes vasos mediastínicos de calibre y trayecto conservados. No se observa derrame pleural. Pericardio sin alteraciones. Corazón de tamaño normal. No se identifican adenopatías mediastínicas, hiliares ni axilares. Esqueleto torácico sin lesiones destructivas evidentes. Imagen de aspecto quístico en polo renal superior derecho.
Impresión: Examen sin hallazgos patológicos significativos.